Hallazgos:
Vía aérea principal permeable. Atelectasia subsegmentaria basal derecha, con algunas focos de condensación lobulillares y densidades centrolobulillares contiguos. No se observan engrosamientos ni derrame pleural. Corazón de tamaño normal. Grandes vasos del mediastino permeables, de calibre normal. No se observan adenopatías mediastínicas. Linfonodos retrocrurales de similar tamaño. Esqueleto torácico sin alteraciones significativas. Calcificaciones esplénicas.

Impresión:
Examen sin evidencias de diseminación torácica. Pequeños focos de condensación lobulillares en el lóbulo inferior derecho, posiblemente inflamatorios/infecciosos.